TC de tórax

Hallazgos:
Tráquea y bronquios principales permeables. No se observan focos de condensación. Nódulos sólidos de hasta 4 mm en el segmento apical (imagen 67) y anterior del lóbulo superior derecho (imagen 125), sin cambios. Nódulos menores de 4 mm (imágenes 149 y 152) adyacentes la cisura menor derecha, sin cambios. Pequeña dilatación bronquial focal en el lóbulo superior derecho (imagen 122), sin cambios. Incurvación broncovascular con material de sutura en el segmento basal posterior del lóbulo inferior izquierdo, sin cambios. Trazas de enfisema centroacinar. No se observa derrame pleural ni pericárdico. Corazón de tamaño normal. Grandes vasos mediastínicos de calibre y trayecto conservado. Reservorio de quimioterapia localizado en la región pectoral izquierda, con extremo distal del catéter en vena cava superior. No se observan linfonodos mediastínicos, hiliares y axilares aumentados de tamaño. Nódulo mamario izquierdo, ovalado y bien delimitado, de 7 mm, sin cambios. No se observan lesiones óseas de aspecto agresivo.

Impresión:
Leve enfisema pulmonar. Pequeños nódulos pulmonares estables. Resto sin cambios significativos que consignar.